Tomografía computada de tórax
Hallazgos: Árbol traqueo-bronquial principal permeable. No se observa focos de condensación. Nódulo sólido del lóbulo inferior derecho de 7 mm vs 5 mm en previo (imagen 181). Nódulos pulmonares de hasta 4 mm distribuidos en todos los lóbulos, estables en número y tamaño. Superficies pleurales y pericárdicas sin alteraciones. Corazón de tamaño normal. Grandes vasos mediastínicos de calibre conservado. Ateromatosis aórtica. No han aparecido adenopatías mediastínicas, hiliares ni axilares. No se identifica lesiones óseas de aspecto agresivo. Resto del estudio no ofrece nuevos hallazgos relevantes que consignar.
Impresión diagnóstica: Aumento de tamaño de nódulo pulmonar en el lóbulo inferior derecho, sugerente de implante. Ateromatosis aórtica. Resto sin cambios.